Hallazgos:
Tráquea y bronquios permeables, de calibre normal. No se observan focos de condensación. Persistencia de los nódulos pulmonares bilaterales sólidos y bien definidos. En particular algunos de los nódulos muestran disminución de tamaño respecto al estudio previo (p.ej. el nódulo de 5 mm del lóbulo superior izquierdo (imagen 120) antes medía 6 mm y otro nódulo del segmento superior del lóbulo inferior izquierdo de 3 mm (imagen 158, antes de 5 mm). La mayoría de los restantes nódulos pulmonares se mantienen estables o de menor tamaño. No han aparecido nuevos nódulos pulmonares. Superficies pleurales y pericardio normales, sin derrame. Aorta torácica de calibre conservado, con diámetro máximo de 36 mm en segmento ascendente. Placas ateromatosas hipodensas en aorta descendente y arco. Tronco de la arteria pulmonar de calibre normal. Reservorio de quimioterapia pectoral derecho, con extremo distal de su catéter en vena cava superior. Corazón de tamaño normal. Calcificaciones en vasos coronarios. No se identifican adenopatías hiliares ni mediastínicas. Esqueleto torácico sin lesiones óseas de aspecto agresivo. Imágenes escleróticas en el séptimo arco costal derecho, sin cambios.

Impresión:
Nódulos pulmonares bilaterales estables y algunos de menor tamaño. No han aparecido nuevos nódulos pulmonares. Aterosclerosis aórtica y coronaria.